Hallazgos:
Vía aérea principal permeable. Focos de vidrio esmerilado y condensación periféricos bilaterales, algunos de morfología redondeada, que comprometen todos los lóbulos pulmonares, con predominio en las regiones basales, con algunos signos de organización. No se observa derrame pleural ni neumotórax. Pequeña calcificación pleural en el lóbulo medio, inespecífica. Grandes vasos mediastínicos de calibre normal. Ateromatosis aórtica. Corazón de tamaño normal. No se observa derrame pericárdico. No se identifican linfonodos mayores de 10 mm. Linfonodos hiliares derechos calcificados. No se aprecian lesiones óseas de carácter agresivo. Hígado de contorno nodular, con hipertrofia del caudado y del segmento lateral del lóbulo izquierdo. Divertículos colónicos.

Impresión diagnóstica:
Neumonía multifocal, con patrón altamente sugerente de COVID-19, con algunos signos de organización. Ateromatosis aortocoronaria. Hígado cirrótico. Divertículos colónicos.